Informe de TC de tórax

Descripción de hallazgos:
Árbol traqueo-bronquial principal permeable. Derrame pleural moderado a izquierda, leve a derecha con atelectasia del lóbulo inferior izquierda y parcial del lóbulo inferior derecho. No se observan engrosamientos nodulares en la pleura. Pulmones sin imágenes de condensación ni nódulos sospechosos. Derrame pericárdico leve. Corazón de tamaño normal. Grandes vasos mediastínicos de trayecto y calibre normales. No se observan linfonodos mediastínicos aumentados de tamaño. Esqueleto torácico sin lesiones traumáticas ni infiltrativas evidentes.

Impresión:
Derrame pleural bilateral, mayor a izquierda. Atelectasia pasiva de los lóbulos inferiores. Derrame pericárdico leve.